Hallazgos:
Árbol traqueo bronquial principal permeable. Parénquima pulmonar de estructura conservada, sin focos de condensación. Atelectasia del lóbulo medio sin evidencias de obstrucción bronquial. Nódulos pulmonares de 3 mm en LSD y nódulo de 2 mm en el LSI. Leve derrame pleural izquierdo. Grandes vasos mediastínicos de calibre normal. Calcificaciones parietales aórticas y de arterias coronarias. Corazón de tamaño normal. Pericardio sin alteraciones. Linfonodos mediastínicos de tamaño normal. Cambios degenerativos columna dorsal.

Impresión:
Pequeños nódulos pulmonares de naturaleza indeterminada. Leve derrame pleural izquierdo. Atelectasia del lóbulo medio. Aterosclerosis aórtica y coronaria.